TOMOGRAFÍA COMPUTADA DE TÓRAX
HALLAZGOS: Árbol traqueo-bronquial principal permeable. No se observa focos de condensación ni nódulos sospechosos. Superficies pleurales y el pericardio sin alteraciones. Corazón de tamaño normal. Ateromatosis coronaria. Grandes vasos mediastínicos de calibre conservado. Placas de ateroma calcificadas aórticas y de vasos supraaórticos. No se observan linfonodos mediastínicos mayores de 10 mm. En el esqueleto torácico no se observan lesiones destructivas. Pequeñas calcificaciones mamarias bilaterales, sin cambios. Reservorio de quimioterapia pectoral derecho con extremo distal del catéter en ubicación cavo atrial.
IMPRESIÓN: Control cáncer de colon, sin signos de diseminación torácica.